Informe de TC de tórax
Hallazgos: La aorta ascendente se ve moderadamente dilatada en la porcion tubular, alcanzando un diámetro máximo de 3,8 cm. , la raíz aórtica se ve de calibre normal. Hay calcificación severa de la válvula aórtica. La aorta ascendente no presenta calcificaciones. Hay calcificación severa del arco aórtico. Moderadas calcificaciones a nivel de la aorta descendente. No observo adenopatías mediastínicas. Corazón de tamaño global conservado. Derrame pericárdico laminar. No observo calcificaciones peri cardicas. Derrame pleural derecho de leve cuantía. Parénquima pulmonar se observa una opacidad plana asociada a bronquiectasia, de aspecto cicatricial a nivel del segmento anterior del lóbulo superior derecho. Bula de 10 mm en lóbulo inferior izquierdo. Nódulo de aproximadamente 1,5 mm en el segmento superior de la língula. Árbol traqueo bronquial principal permeable. Arteria pulmonar de calibre normal. Fracturas costales consolidadas a izquierda.
Impresión: Esclerosis severa calcificada de la válvula aórtica. Dilatación leve a moderada de la aorta ascendente. Arco aórtico “en porcelana”. Pequeño nódulo pulmonar de aspecto más bien benigno, dado su pequeño tamaño. Derrame pericárdico laminar, mínimo derrame pleural derecho.